Tomografía computada de tórax

Descripción de hallazgos:
Se identifica múltiples nódulos pulmonares bilaterales distribuidos al azar, de distintos tamaños, los mayores de aproximadamente 4 cm. con realce periférico con el medio de contraste. No se observa foco de condensación. No se observa derrame pleural. Cámaras cardíacas de tamaño normal. Arbol tráqueo bronquial principal permeable. Linfonodos mediastínicos aumentados de tamaño paratraqueal inferior derecho de aproximadamente 15 mm. de diámetro y paracardiaco derecho de aproximadamente 12 mm. de diámetro. No se observa lesiones en el esqueleto visible.

Impresión diagnóstica:
Nódulos pulmonares bilaterales compatibles con metástasis.